TC de tórax
Hallazgos: Árbol tráqueo bronquial principal permeable. Pulmones adecuadamente insuflados. No se observa foco de condensación. Nódulo pulmonar de 2 mm. (imagen 249) adyacente a imagen quística en el segmento basal posterior del nódulo inferior izquierdo. Pequeños granulomas calcificados izquierdo. Superficies pleurales y pericárdica sin alteraciones. Corazón de tamaño normal. Grandes vasos mediastínicos de calibre y trayecto conservado. Placas calcificadas aorto coronarias. No se observa linfonodos mediastínicos mayores de 10 mm. de diámetro menor. Esqueleto torácico sin lesiones traumáticas ni destructivas evidentes. En el segmento lateral hepático se identifica imagen hipodensa de hasta 28 mm. Nefrolitiasis no obstructiva de hasta 8 mm. a izquierda.
Impresión: Quiste del espacio aéreo basal izquierdo asociado a un pequeño nódulo. Ateromatosis aorto-coronaria calcificada. Se sugiere controlar.